TC de tórax
Descripción de hallazgos: Árbol traqueobronquial principal permeable. Patrón micronodular centrolobulillar bilateral en vidrio esmerilado de predominio superior. También se observa algunos micronódulos subpleurales y cisurales bilaterales superiores. Vidrio esmerilado periférico en los lóbulos inferiores, con algunas bandas parenquimatosas, sin bronquiolectasias por tracción ni panal. No se identifican nódulos de aspecto sospechoso. Superficies pleurales y pericardio sin alteraciones. Corazón de tamaño normal. Calcificaciones coronarias. Grandes vasos mediastínicos de trayecto calibre normal. Calcificaciones aórticas. Linfonodo paratraqueal inferior derecho de 11 mm. No se identifican lesiones óseas de aspecto agresivo. Disminución difusa de la densidad hepática, compatible con esteatosis. Calcificaciones hepáticas.
Impresión: Patrón micronodular pulmonar bilateral de predominio superior, sugerente de neumoconiosis (silicosis), concordante con el antecedente clínico. Vidrio esmerilado bibasal, que puede ser inflamatorio o corresponder a enfermedad pulmonar intersticial. Adenopatía paratraqueal baja derecha. Ateromatosis aortocoronaria. Esteatosis hepática difusa.